Tomografía computada de tórax
Hallazgos: Tráquea y bronquios principales permeables. Pulmones bien insuflados, no se observan imágenes de condensación. Nódulo en vidrio esmerilado de 5 mm en segmento posterior del lóbulo superior derecho (imagen 55) y 6 mm segmento anterior del lóbulo superior izquierdo (imagen 100). Nódulos de 2 mm en segmento apical y posterior derecho (imagen 42 y 53), de 4 mm en segmento superior del lóbulo inferior derecho (imagen 158) y de 3 mm en segmento anterior del lóbulo superior derecho y en lóbulo medio (imagen 168 y 176). Nódulos de 3 mm en segmento basal posterior (imagen 180) y basal lateral (imagen 208) del lóbulo inferior izquierdo. Los nódulos mencionados no presentan cambios significativos. Opacidades en vidrio tenues en lóbulos inferiores sin variación. Superficies pleurales y pericardio sin alteraciones. Corazón de tamaño normal. Pequeña cantidad de líquido pericárdico. Grandes vasos mediastínicos de trayecto y calibre normal. Ateromatosis calcificada en aorta descendente. Como variante se identifica tronco tirocervical izquierdo con origen en arco aórtico. No se observan linfonodos mediastínicos mayores de 10 mm. No se observan lesiones óseas traumáticas ni destructivas.
Impresión diagnóstica: Nódulos pulmonares bilaterales sin cambios significativos en comparación con estudio previo. Ateromatosis aórtica.